Informe de TC de tórax

Descripción de hallazgos:
Tráquea y bronquios principales permeables. Extensas áreas de relleno alveolar que compromete casi completamente campo derecho, y algunos focos parcheados en la periferia del lóbulo superior izquierdo, sin lesiones pulmonares cavitadas ni nodulares. En el resto del parénquima pulmonar es visible mínimo enfisema, y atelectasia pasiva parcial de los segmentos basales de lóbulos inferiores. Derrame pleural bilateral de escasa cuantía. Ateroma severo de la aorta torácica. Caracterizado por placas calcificadas, que también compromete troncos supraaórticos, y arterias coronarias. Arteria pulmonar de calibre normal. Adenopatías en hilio pulmonar derecho, subcarinal y paratraqueales, no confluentes. Esófago torácico difusamente dilatado, lo que sugiere un trastorno motor. En imágenes de abdomen superior se observa adenopatía paraaórtica izquierda de 13 mm.

Impresión diagnóstica:
Extensas opacidades de relleno alveolar multifocal, de predominio en campo derecho, como primera posibilidad de naturaleza inflamatorio - Infecciosa, no se puede descartar neoplasia subyacente. Adenopatías hiliares y mediastínicas, adenopatía retroperitoneal como hallazgo incidental. Derrame pleural de leve cuantía.